TC de tórax

Hallazgos:
Árbol traqueo-bronquial principal permeable. No se observa imágenes de condensación. Nódulo de 3 mm en el lóbulo medio(imagen 255), de forma poligonal, con aspecto de linfonodo. nódulo de 3 mm en el lóbulo inferior izquierdo (imagen 217 y nódulo de 2- 3 mm en el lóbulo inferior derecho, segmento basal anterior (imagen 118). Enfisema centrolobulillar y paraseptal de predominio en lóbulos superiores. Leve derrame pleural derecho. No se observa derrame pericárdico. Corazón de tamaño normal. Grandes vasos mediastínicos de trayecto y calibre normales. Ateromatosis cálcica en el arco aórtico y aorta descendente. No se observan linfonodos mediastínicos o hiliares aumentados de tamaño. Linfonodos cervicales inferiores y axilares normales. Esqueleto torácico sin lesiones traumáticas ni destructivas.

Impresión diagnóstica:
Leve derrame pleural derecho. Enfisema pulmonar. Pequeños nódulos pulmonares inespecíficos.